Tomografía computada de tórax

Hallazgos:
Examen técnicamente adecuado, con buena opacificación de la arteria pulmonar y sus ramas. Presencia de defectos de llene endoluminales de ubicación central en las ramas segmentarias del lóbulo superior derecho para los segmentos apical y posterior, compatibles con trombos. Similares defectos son visibles en la arteria pulmonar izquierda, ramas segmentarias para el lóbulo superior izquierdo, língula y segmento anteromedial del lóbulo inferior izquierdo. Tronco de la arteria pulmonar de calibre aumentado, mide 36 mm de diámetro, ya presente en exámenes previos. Restantes grandes vasos mediastínicos sin alteraciones. Ateromatosis cálcica de vasos supraaórticos, del cayado aórtico y de vasos coronarios. Cámaras cardiacas de tamaño conservado, con relación VD/VI < 1. Irregularidad de la pared de ambas aurículas, sin cambios. Catéteres venosos centrales, yugular y subclavio derechos, con sus extremos distales en vena cava superior. La colección del mediastino inferior ha desaparecido casi completamente, actualmente laminar, sin embargo son visibles algunas pequeñas burbujas en su interior, impresionando estar comunicada ésta, con el plano hipodermico subxifoideo, donde se encuentran las grapas quirurgicas de la linea media abdominal. Persiste edema del tejido adiposo y leve cantidad de líquido en mediastino anterior, sin cambios significativos Leve derrame pleural bilateral con atelectasias pasivas parciales de ambos lóbulos inferiores. Derrame pericardio, de menor cuantía que en examen previo. No se observan linfonodos mediastínicos aumentados de tamaño. Árbol traqueo-bronquial principal permeable, con escaso contenido de partes blandas en su tercio medio, sugerente de secreciones y tubo traqueal en su interior, cuyo extremo distal se ubica en el bronquio fuente derecho. Existe contenido hipodenso endoluminal en el bronquio segmentario para el lóbulo inferior izquierdo, el cual oblitera completamente su lumen, sugerente de secreciones, no presente en examen previo. Tenue vidrio esmerilado en ambos lóbulos superiores. Sonda enteral en esófago torácico con su extremo distal a nivel del cuerpo gástrico. Cambios post-quirúrgicos en la pared anterior del tórax, con presencia de alambres de estereotomía bien alineados y continuos.

Impresión:
Signos de tromboembolismo pulmonar agudo, sin signos evidentes de sobrecarga de cavidades derechas, según lo descrito. Intubación mono bronquial derecha. Contenido hipodenso sugerente de tapón mucoso determinando obliteración completa del lumen del bronquio para el lóbulo inferior izquierdo. Colección mediastínica inferior con impresiona en comunicación con el plano hipodérmico. Leve derrame pleural bilateral Derrame pericardico de menor cuantía que en examen previo. Resto del examen sin cambios significativos.